TC de tórax
Hallazgos: Se logra adecuado contraste a nivel de arteria pulmonar y ramas segmentarias. Defectos de llene sugerentes de trombos en arteria interlobar con extensión a las ramas segmentarias basales del LID, rama del segmento antero del LSD. También se observa defecto de llene en la rama basal lateral del LII. Arteria pulmonar a nivel de la bifurcación de calibre normal. Cámaras cardiacas de tamaño normal, sin desviación de septo y con relación VD/VI menor a 1. Árbol tráqueo-bronquial principal permeable. Grandes vasos mediastínicos de trayecto y calibre normal. Pulmones bien insuflados, sin imágenes de condensación. Atelectasia subsegmentaria del LM. El nódulo descrito en la región central del LM, ha prácticamente desaparecido. No se observa derrame pleural. No se observa linfonodos mediastínicos aumentados de tamaño. Esófago dilatado.
Impresión: Tromboembolismo pulmonar sin signos de sobrecarga ventricular